TC de tórax
Descripción de hallazgos: Árbol tráqueo bronquial principal permeable. En el mediastino por sobre la carina y lateralizado izquierda se observa una formación ovoidea con un nivel líquido, que impresiona está relacionado con la pared del esófago, de contornos bien definidos, sin cambios inflamatorios asociados. Esófago distendido moderadamente y con líquido en su espesor. No se observan engrosamientos de la pared del esófago. Pulmones adecuadamente insuflados. No se observa foco de condensación. Opacidad nodular de 5 mm en el lóbulo inferior derecho con calcificación central, de aspecto benigno. Granuloma calcificado en el lóbulo inferior izquierdo. Superficies pleurales y pericardio sin alteraciones. Corazón de tamaño normal. Grandes vasos mediastínicos de calibre y trayecto conservados. No se observa linfonodos mediastínicos aumentados de tamaño. Formación nodular con contenido líquido en la base de diafragmática derecha, que puede corresponder a un pequeño quiste, un defecto o lobulación diafragmática. Esqueleto torácico sin lesiones líticas ni infiltrativas evidentes.
Impresión: Examen sin evidencias de compromiso secundario. Formación hidroaérea en el mediastino medio que impresiona corresponder a un divertículo esofágico